INFORME DE TC DE TÓRAX
DESCRIPCIÓN DE HALLAZGOS: Vía aérea principal permeable, con leve engrosamiento de la pared. Enfisema de predominio centrolobulillar en ambos lóbulos superiores. No se observan imágenes de condensación ni nódulos pulmonares mayores de 4 mm. Superficies pleurales y pericardio sin alteraciones. Grandes vasos hiliares y mediastínicos de trayecto normal. Aorta ascendente y descendente dilatadas, miden 38 mm y 28 mm respectivamente. Placas de ateroma calcificadas en aorta ascendente, arco aórtico, vasos supraaórticos y arterias coronarias derecha e izquierda. Corazón de tamaño normal. No se observan linfonodos mediastínicos aumentados de tamaño. Esqueleto torácico sin evidencias de lesiones traumáticas ni infiltrativas. Espondilosis dorsal.
IMPRESIÓN DIAGNÓSTICA: Enfisema centrolobulillar. Ateromatosis aórtica, coronaria y de vasos supraaórticos.